TC de tórax
Descripción de hallazgos: Árbol traqueobronquial principal permeable. Contenido hipodenso en el lumen del bronquio lingular, posiblemente secreciones. Pulmones adecuadamente insuflados. No se observa foco de condensación. Patrón de atenuación en mosaico bibasal, sin atrapamiento aéreo significativo, inespecífico. Pequeño nódulo pulmonar sólido de 2 mm (imagen 121) en el segmento superior del LID. No se observa nódulos sospechosos. Superficies pleurales y pericárdica sin alteraciones. Corazón de tamaño normal. Aneurisma del septo interauricular, de 9 mm de profundidad. Grandes vasos mediastínicos de trayecto y calibres normales, el tronco de la arteria pulmonar mide 25 mm. No se observa linfonodos mediastínicos o hiliares mayores de 10mm. Esqueleto óseo sin lesiones de aspecto traumático o infiltrativo. Nódulo tiroideo hipodenso izquierdo
Impresión: Nódulo tiroideo izquierdo.